Descripción de hallazgos:
Se obtuvo regular opacificación de la arteria pulmonar y sus ramas. Defecto neto endoluminal no oclusivo, en la bifurcación arterial para los segmento basales posterior y lateral del lóbulo inferior izquierdo, compatible con trombo, probablemente no reciente. Tronco de la arteria pulmonar de 30 mm de diámetro. Relación VD/VI < 1. Grandes vasos mediastínicos sin alteraciones. Corazón aumentado de tamaño. Pericardio sin alteaciones. Placas de ateroma calcificadas en coronarias y válvula aortica. No se observan linfonodos mediastínicos aumentados de tamaño. Leve derrame pleural bilateral, mayor a izquierda. Árbol traqueo-bronquial principal permeable. Pulmones hipoinsuflados, sin imágenes de condensación ni nódulos mayores a 5 mm. Cambios degenerativos multisegmentarios en el esqueleto torácico. Cambios posquirúrgicos de gastrectomía tubular en manga. Nódulo suprarrenal izquierdo, de 18 mm y -45 UH, compatible con mielolipoma. Nodulo tiroideo izquierdo de 9 mm.

Impresión diagnóstica:
Defecto no oclusivo en rama arterial pulmonar para segmento basal izquierdo, sugerente de material organizado de tomboembolismo no reciente. Leve dilatación de la arteria pulmonar. Leve derrame pleural bilateral, mayor a izquierda. Cardiomegalia. Nódulo suprarrenal izquierdo, compatible con mielolipoma. Nódulo tiroideo izquierdo.